Descripción de hallazgos:
Examen técnicamente adecuado, con buena opacificación de la arteria pulmonar y sus ramas. No se observan defectos de llene en el árbol arterial pulmonar compatibles con trombo. Tronco de la arteria pulmonar de 27 mm de diámetro. Cámaras cardíacas de tamaño conservado, con relación VD-VI menor a uno. Grandes vasos mediastínicos sin alteraciones. No se observan linfonodos mediastínicos aumentados de tamaño. Superficies pleurales y pericardio sin alteraciones. Árbol tráqueo-bronquial principal permeable. Leve engrosamiento bronquial difuso. Pulmones adecuadamente insuflados, sin imágenes de condensación. Pequeño nódulo sólido de 4 mm en el segmento basal lateral del lóbulo inferior derecho (imagen 199). Pequeñas bandas atelectásicas subsegmentarias basales izquierdas. Esqueleto torácico sin lesiones óseas traumáticas ni infiltrativas evidentes.

Impresión diagnóstica:
Examen sin evidencias de tromboembolismo pulmonar. Nódulo pulmonar sólido de 4 mm basal derecho, de naturaleza indeterminada. Pequeñas bandas atelectásicas subsegmentarias basales izquierdas.